Tomografía computada de tórax
Hallazgos: Árbol traqueo-bronquial principal permeable. Pequeños nódulos pulmonares bilaterales, sin cambios respecto a estudio previo. No se observa imágenes de condensación ni han aparecido otros nódulos. Superficies pleurales y pericardio sin alteraciones. Corazón de tamaño normal. Calcificaciones coronarias. Grandes vasos mediastínicos de trayecto y calibre normales. Calcificaciones aórticas a nivel del arco y vasos supraaórticos. No se identifican adenopatías mediastínicas. Reservorio de QMT en pared torácica superior derecha, extremo de catéter en aurícula derecha. Cambios degenerativos extensos en columna dorsal, sin evidencia de lesiones de aspecto agresivo.
Impresión: Pequeños nódulos pulmonares estables en número y tamaño. Ateromatosis aortocoronaria.